Tomografía computada de tórax

Descripción de hallazgos:
Se logra adecuado contraste a nivel de arteria pulmonar y ramas segmentarias. No se observan defectos de llene sugerentes de trombos. Arteria pulmonar a nivel de la bifurcación de calibre aumentado, mide 32 mm. Cardiomegalia global con relación VD/VI menor a 1. En ventrículo izquierdo, hacia el apex se observa una dilatación aneurismática sacular de 23 x 32 mm. Reflujo de contraste a vena cava inferior. Árbol tráqueo-bronquial principal permeable. Tubo traqueal a 20 mm de la carina. Moderado neumotórax a izquierda y leve a izquierda. Leva a moderado derrame pleural a derecha asociado a atelectasia de segmentos adyacentes. Leva derrame pleural a izquierda. Algunos focos de relleno alveolar en segmentos basales de lóbulos inferiores. Catéter Swan Ganz con extremo distal en tronco interlobar derecho. Dos tubos de drenaje ingresando por región subesternal con extremo distal en mediastino anterior a nivel del arco aórtico. Se observa enfisema de partes blandas en relación a estos. Tubo de drenaje ingresando por pared torácica anterior izquierda, con extremo distal en mediastino medio, adyacente a vena pulmonar inferior izquierda. Esternotomía con suturas metálicas continuas.

Impresión diagnóstica:
Examen sin evidencia de tromboembolismo pulmonar. Neumotórax bilateral, moderado a izquierda y leve a derecha. Derrame pleural bilateral, leve a izquierda y leve a moderado a derecha. Dilatación aneurismática sacular del ventrículo izquierdo, sin evidencia de trombos Dilatación de la vena pulmonar lo que puede estar en el contexto de hipertensión pulmonar. Algunos focos de relleno alveolar en segmentos basales de lóbulos inferiores. /addendum 19-Aug-13 Addendum creado por [NOMBRE] Addendum: EXAMEN INFORMADO Y VALIDADO POR DR. [NOMBRE] Y DR. [NOMBRE], DRA. [NOMBRE] APARECE POR ERROR DE TIPEO.